Tomografía computada de tórax
Hallazgos: Defecto de llene en la arteria pulmonar derecha que se extiende hacia la arteria del lóbulo superior derecho y del lóbulo inferior derecho, con extensión a los segmentos anterior del LSD y basales del LID. Arteria pulmonar de diámetro normal. Relación VD/VI menor a 1. Condensación de base periférica de los segmentos anterior del lóbulo superior derecho y de los segmentos basal anterior y basal lateral del lóbulo inferior derecho Árbol traqueo-bronquial principal permeable. Pulmones adecuadamente insuflados, sin imágenes de condensación ni nódulos. Superficies pleurales y pericardio sin alteraciones. Corazón de tamaño normal. Grandes vasos mediastínicos de trayecto y calibre normales. No se observan linfonodos mediastínicos aumentados de tamaño. Esqueleto torácico sin lesiones. Defecto hipodenso de contorno convexo en la vena cava inferior.
Impresión diagnóstica: Tromboembolismo pulmonar que compromete la arteria pulmonar derecha y se extiende hacia las ramas de los lóbulos superior e inferior derecho. Focos de infarto-hemorragia pulmonar en el lóbulo superior e inferior a derecha. No hay signos de sobrecarga ventricular derecha ni hipertensión pulmonar. Imagen sugerente de trombo en la VCI.